TC de tórax
Hallazgos: Árbol traqueo-bronquial principal permeable, con algunas secreciones traqueales. Pulmones sin imágenes de condensación ni nódulos sospechosos. Pericardio sin alteraciones. No se observa derrame pleural. Corazón de tamaño normal. Aorta elongada. Resto de los grandes vasos mediastínicos de calibre conservado. Placas de ateroma aortocoronarias. No se observa linfonodos mediastínicos aumentados de tamaño. Linfonodos hiliares derechos de hasta 8 mm, sin cambios. Esqueleto torácico sin lesiones destructivas. Pequeña lesión esclerótica del cuerpo de C5, de aspecto no agresivo. Secuela traumática del octavo arco costal posterior izquierdo. Nódulo tiroideo ístmico e izquierdos hipodensos de hasta 8 mm.
Impresión diagnóstica: Examen sin evidencias de diseminación torácica. Ateromatosis aortocoronaria. Nódulos tiroideos.